Tomografía computada de tórax

Hallazgos:
El árbol tráqueo bronquial principal se observa permeable. Atelectasia de lóbulo medio y segmentos basales de lóbulo inferior derecho secundario a severo derrame pleural. Imágenes de relleno alveolar “en vidrio esmerilado” en la periferia de lóbulo superior izquierdo. Corazón de tamaño normal. No observo derrame pericárdico. Aorta de calibre conservado. Linfonodos mediastínicos menores a 10 mm de diámetro. Alambres de sutura esternal.

Impresión:
Derrame pleural derecho de carácter severo asociado a atelectasia de lóbulo medio y segmentos basales de lóbulo inferior derecho.